TC de tórax
HALLAZGOS: Pequeños nódulos calcificados de 3 mm de diámetro en el segmento apical del lóbulo superior derecho. No se observa compromiso intersticial. El árbol traqueo bronquial principal se observa permeable. Calcificaciones parietales en la aorta. Dilatación del esófago. No se observa linfonodos mediastínicos aumentados de tamaño.